HALLAZGOS:
Examen limitado por artefacto de movimiento que limita la evaluación de ramas subsegmentarias. Se obtiene adecuada opacificación de la arteria pulmonar y sus ramas. Tronco de la arteria pulmonar de calibre normal (2,3 cms). No se observan imágenes endoluminales sugerentes de trombos. Árbol traqueobronquial principal permeable. Aorta descendente presenta algunas calcificaciones parietales calcificadas. No se observan focos de condensación ni derrame pleural. Corazón de tamaño normal. No se observa derrame pericárdico. No observo adenopatías mediastínicas mayores a 10 mm. Espondilosis dorsal.

IMPRESIÓN:
Examen negativo para tromboembolismo pulmonar. Enfermedad ateromatosa cálcica aorta descendente. Espondilosis dorsal.